TC DE TÓRAX
HALLAZGOS: Vía aérea principal permeable. No se observan focos de condensación ni nódulos mayores a 4 mm. No se observa derrame pleural. No se observa linfonodos mediastínicos aumentados de tamaño. Corazón de tamaño normal. Grandes vasos mediastínicos de trayecto y calibre normal. No se observan lesiones óseas de aspecto agresivo.
IMPRESIÓN: Examen sin evidencia de compromiso intratoracico de su patología de base.